TOMOGRAFÍA COMPUTADA DE TÓRAX

HALLAZGOS:
Vía aérea principal permeable. No se observa focos de condensación ni nódulos pulmonares sospechosos. No se observa derrame pleural. Grandes vasos del mediastino de calibre normal. Calcificaciones parietales aórticas, no se observa compromiso cálcico de la raíz aórtica ni de la aorta ascendente. Corazón de tamaño normal. Extensas calcificaciones en arterias coronarias. No se observa derrame pericárdico. No se observa adenopatías mediastínicas. Esqueleto torácico sin lesiones infiltrativas.

IMPRESIÓN:
Ateromatosis aortocoronaria.